INFORME DE TC DE TÓRAX

DESCRIPCIÓN DE HALLAZGOS:
Árbol traqueo-bronquial principal permeable. Tubo endotraqueal en posición baja a aproximadamente 17 mm de la carina. Sonda enteral con extremo distal en estómago. Foco de condensación atelectásico de los segmentos basales del lóbulo inferior izquierdo. Atelectasia parcial del lóbulo inferior derecho. No se identifican nódulos sospechosos. No se observa derrame pleural ni neumotórax. Corazón de tamaño normal. Pericardio sin alteraciones. Grandes vasos mediastínicos de trayecto y calibre normales. No se observan linfonodos mediastínicos aumentados de tamaño. Esqueleto torácico sin lesiones traumáticas ni infiltrativas evidentes.

IMPRESIÓN:
Tubo endotraqueal en posición baja. Foco de condensación-atelectasia de los segmentos basales del lóbulo inferior izquierdo. Atelectasia parcial del lóbulo inferior derecho.